HALLAZGOS: Adecuada opacificación de la arteria pulmonar y sus ramas, no identificando trombos. Tronco de la arteria pulmonar mide 22 mm. Restantes grandes vasos mediastínicos de calibre y trayecto conservados. Ateromatosis mixta de arco aórtico y aorta descendente. Arterias bronquiales de calibre conservado. Corazón de tamaño normal, sin signos de sobrecarga ventricular derecha. En la base de la orejuela del atrio izquierdo, se identifica una imagen nodular hipodensa aparentemente adherida la pared de 15 mm. No se reconoce derrame pericárdico. No se identifican adenopatías mediastínicas. Vía aérea central permeable. No se identifican focos de condensación ni nódulos sospechosos. Atelectasias subsegmentarias en lóbulo medio, língula y en ambos lóbulos inferiores. Esqueleto sin lesiones infiltrativas o traumáticas. Nódulo tiroideo izquierdo de 15 mm. Lesión de aspecto quística renal izquierda de 25 mm. Divertículos de colon.
IMPRESIÓN: Examen sin evidencia de tromboembolismo pulmonar. Imagen nodular en relación a la base de la orejuela izquierda, hallazgo que puede corresponder a un trombo o una lesión sólida. Enfermedad ateromatosa aórtica. Puede ser útil evaluar con resonancia magnética cardiaca.